Informe de TC de tórax
Hallazgos: Árbol traqueo-bronquial principal permeable. Múltiples opacidades de relleno alveolar y en vidrio esmerilado en focos parchados bilaterales, presentes en todos los segmentos, más marcado en lóbulos superiores, asociado a engrosamiento septal. También se observan nódulos centrilobulillares en segmentos basales. Leve derrame pleural bilateral, con atelectasias pasivas de los segmentos basales posteriores. Atelectasia subsegmentaria en la língula. Aumento del calibre del tronco de arteria pulmonar, mide 33 mm. Calcificaciones parietales de la aorta y vasos coronarios. Corazón aumentado de tamaño. Adenopatía paratraqueal inferior derecha de 13 mm y retrotraqueal de 14 mm. No se observan lesiones óseas traumáticas ni destructivas. Espondilosis dorsal. Aumento de tamaño tiroideo difuso. PICC line izquierdo con extremo distal en vena cava superior. Sonda de alimentación por esófago torácico con extremo distal en duodeno.
Impresión: Patrón de relleno alveolar multifocal, en el diagnóstico diferencial a considerar hemorragia alveolar, edema y etiología infecciosa. Signos de hipertensión pulmonar. Derrame pleural bilateral. Ateromatosis cálcica aortocoronaria. Bocio tiroideo.